TC de tórax

Descripción de hallazgos:
Se logra adecuado contraste a nivel de arteria pulmonar y ramas segmentarias. No se observan defectos de llene sugerentes de trombos. A nivel de la bifurcación se observa aumento de calibre del tronco de la arteria pulmonar que mide 37 mm. Aumento del tamaño cardiaco a expensas de un mayor volumen de las cavidades izquierdas. Leve derrame pericárdico. Grandes vasos mediastínicos de trayecto y calibre normal. Árbol tráqueo-bronquial principal permeable. Pulmones bien insuflados. Densidades focales en vidrio esmerilado peribroncovasculares bilaterales y engrosamiento del intersticio peribroncovascular. Derrame de leve cuantía, mayor a derecha. No se observa linfonodos mediastínicos mayores de 10 mm.

Impresión diagnóstica:
Examen negativo para tromboembolismo pulmonar. Cardiomegalia a expensas de aumento de volumen de cavidades izquierdas. Opacidades en vidrio esmerilado y engrosamiento del intersticio peribroncovascular, hallazgos que podrían estar en contexto de edema pulmonar. Signos de hipertensión pulmonar. Derrame pleural bilateral y derrame pericárdico de leve cuantía.